Hallazgos: Se logra adecuado contraste a nivel de arteria pulmonar y ramas segmentarias. No se observan defectos de llene sugerentes de trombos. Arteria pulmonar a nivel de la bifurcación de calibre normal. Cámaras cardiacas de tamaño normal, sin desviación de septo y con relación VD/VI menor a 1. Árbol tráqueo-bronquial principal permeable. Grandes vasos mediastínicos de trayecto y calibre normal. Pulmones bien insuflados Condensación de base pleural y cisural del segmento posterior del lóbulo superior derecho. Extensa condensación del lóbulo medio, sin áreas cavitadas. Bandas atelectásicas en ambas bases pulmonares. Derrame pleural laminar derecho. No se observa linfonodos mediastínicos aumentados de tamaño.
Impresión: Examen negativo para tromboembolismo pulmonar. Focos de condensación del lóbulo superior derecho y del lóbulo medio, sugerente de neumonia multifocal. Bandas atelectásicas bibasales.